Hallazgos: Árbol tráqueo bronquial principal permeable, con tubo endotraqueal con extremo inferior a 11 mm craneal de la carina. Condensación y atelectasia de segmentos basales de ambos lóbulos inferiores y atelectasia parcial del segmento superior de ambos lóbulos inferiores. Engrosamiento de septos interlobulillares bilateral, mas evidente hacia anterior y apical en lóbulos superiores. Imagen lineal que retrae discretamente el parénquima adyacente a nivel del segmento superior del LII de aspecto residual, no evidente en estudio previo. Se identifica una segunda banda cicatricial a nivel de la língula, asociada a imagen nodular de 16 mm, sin cambios con respecto a estudio de 2013. Derrame pleural laminar bilateral, mayor a derecha con densidad cercana al agua. Pericardio sin alteraciones. Corazón de tamaño normal. Calcificación válvula aórtica y de arterias coronarias. Grandes vasos mediastínicos de calibre y trayecto conservados. Calcificaciones parietales aórticas. Catéter venoso central derecho con extremo distal en vena cava superior. A nivel del mediastino anterior se identifica pequeña imagen de densidad de partes blandas, de hasta 10 mm, que impresiona corresponder a tejido tímico. Linfonodos paracardiacos derechos de discreto mayor tamaño respecto a estudio previo, el mayor de hasta 9 mm, en su eje corto. Linfonodo hiliar izquierdo calcificado, sin cambios. Adenopatias axilares bilaterales de hasta 10 mm. Múltiples lesiones osteolíticas y escleróticas a nivel de cuerpos vertebrales y elementos posteriores del esqueleto axial, costillas, esternón y escápulas. Acuñamiento anterior del cuerpo vertebral de T8 y esclerosis secundaria, compatible con fractura a este nivel. Hernia hiatal.
Impresión diagnóstica: Atelectasia de segmentos basales de ambos lóbulos inferiores. Signos de edema pulmonar intersticial. Derrame pleural laminar bilateral, mayor a derecha. Múltiples lesiones osteolíticas y escleróticas del esqueleto torácico y fractura por aplastamiento de T8 que impresionan corresponder compromiso secundario. Adenopatias axilares bilaterales. Ateromatosis aorto-coronaria.